TC de tórax
Descripción de hallazgos: Árbol traqueo-bronquial principal permeable. Derrame pleural izquierdo laminar, menor que en examen previo, con mayor reexpansión del lóbulo inferior ipsilateral. Bandas atelectásicas bibasales. No se identifica imágenes de condensación ni nódulos sospechosos. Pequeño nódulo de 3 mm en el segmento basal lateral del lóbulo inferior derecho, sin cambios. Corazón de tamaño normal. Pericardio sin alteraciones. No se observa linfonodos mediastínicos aumentados de tamaño. Pequeña hernia hiatal por deslizamiento. Esqueleto torácico sin lesiones infiltrativas.
Impresión: Derrame pleural izquierdo laminar residual. Bandas atelectásicas bibasales.